Tomografía computada de tórax
Antecedentes clínicos: Trombosis mesentérica. Obs perforación intestinal. Hemorragia alveolar.
Hallazgos: Tubo traqueal bien situado. Moderado derrame pleural bilateral, sin signos de tabicación. Atelectasia pasiva de lóbulos inferiores asociado al derrame. Aumento atenuación en vidrio esmerilado bilateral, de predominio central, asociado leve engrosamiento de las cisuras. Aorta torácica y arteria pulmonar de calibre conservado. Corazón aumentado de tamaño, particularmente la aurícula izquierda. No se observan adenopatías mediastínicas o hiliares. Aumento calibre de arterias bronquiales. Circulación colateral periesofágica. Esófago distendido con líquido en su interior y sonda enteral avanzada al abdomen. No se observan adenopatías cervicales inferiores axilares. Estructura ósea sin lesiones.
Impresión: Moderado derrame pleural bilateral. Atelectasia en los lóbulos inferiores asociado al derrame. Leve aumento de atenuación en vidrio esmerilado bilateral que según antecedentes corresponde a una hemorragia alveolar en vías de resolución.